Tomografía computada de tórax
Hallazgos: Árbol traqueo-bronquial principal permeable. Se ha resuelto parcialmente los focos de condensación pulmonar bilaterales, con persistencia de alguna foco pequeño, peribronquiales de de morfología nodular e irregular, vidrio esmerilado y engrosamiento bronquial. No han aparecido otros focos de condensación. No se observan nódulos sospechosos. Atelectasias subsegmentarias bilaterales, mayor en las bases. Leve enfisema pulmonar centrolobulillar en lóbulos superiores. Pequeños nódulos calcificados bilaterales menores de 2 mm, de aspecto benigno. Superficies pleurales y pericardio sin alteraciones. Corazón de tamaño normal. Grandes vasos mediastínicos de trayecto y calibre normales. Aorta ascendente mide 41 mm. Ateromatosis calcificada aortica y coronaria. No se observan linfonodos mediastínicos aumentados de tamaño. Esqueleto torácico sin lesiones destructivas e infiltrativas evidentes. Espondilosis dorsal.
Impresión diagnóstica: Resolución parcial de los focos de condensación pulmonar basales bilaterales. Atelectasias subsegmentarias bilaterales. Enfisema pulmonar leve. Leve dilatación de aorta ascendente. Ateromatosis calcificada aortocoronaria.